Tomografía computada de tórax

Descripción de hallazgos:
Árbol traqueo-bronquial principal permeable. No se observan foco de condensación ni nódulos pulmonares. Banda atelectásicas subsegmentarias basales derechas. No se observan derrame pleural ni pericárdico. Corazón de tamaño normal. Grandes vasos mediastínicos de calibre conservado. Ateromatosis aórtica. No se observan linfonodos mediastínicos mayores de 10 mm. Linfonodo prominente paracardíaco de 4 mm. Linfonodos mediastínicos e hiliares izquierdos calcificados. Esqueleto torácico sin lesión destructiva. Hemangioma en cuerpo vertebral T6. Cambios degenerativos en la columna dorsal. Cirrosis hepática. Bazo aumentado tamaño, mide hasta 16 mm.

Impresión diagnóstica:
Examen sin evidencia de diseminación torácica. Linfonodo paracardíaco prominente. Ateromatosis aórtica. Cirrosis hepática. Esplenomegalia.